TC de tórax
Hallazgos: Artefacto por movimiento cardíaco, que degrada la calidad de imagen, buena opacificación de la arteria pulmonar y sus ramas. No se observa defectos de llene en el árbol arterial pulmonar compatibles con trombos. Tronco de la arteria pulmonar de 23 mm de diámetro. Cámaras cardiacas de tamaño conservado, con relación VD/VI < 1. Restantes vasos mediastínicos sin alteraciones. No se observa linfonodos mediastínicos aumentados de tamaño. No se observa derrame pleural ni pericárdico. Árbol traqueo-bronquial principal permeable. Secreciones traqueales. Engrosamiento de paredes bronquiales. Relleno alveolar nodular confluente parcheado de distribución peribroncovascular y centrolobulillar, principalmente en lóbulos superiores y medio y, de menor magnitud en segmentos superiores de lóbulos inferiores. De las opacidades nodulares descritas, destacan 2 condensantes en el lóbulo medio, la mayor de 17 mm y que correspondía al nódulo cavitado descrito en examen previo. Esqueleto torácico sin lesiones traumáticas ni infiltrativas evidentes. Sonda enteral avanzada a yeyuno proximal. Catéter central izquierdo con extremo distal en vena cava superior.
Impresión: Examen sin evidencias de tromboembolismo pulmonar. Los hallazgos descritos en el parénquima pulmonar son compatibles con cuadro inflamatorio-infeccioso, concordante con diagnostico de referencia.